Descripción de hallazgos:
Artefacto de movimiento respiratorio. Árbol tráqueo bronquial principal permeable. Impactaciones mucosas en la língula y en lóbulos inferiores, mayor a izquierda. Nódulos subpleurales a derecha de 6 mm en el lóbulo medio (imagen 208) y de 11 mm en el segmento basal lateral (imagen 217). Se identifica una opacidad de relleno alveolar en el segmento posterior del lóbulo superior derecho, mal definida, rodeada de vidrio esmerilado y otros focos de relleno alveolar más pequeños peribroncovascular en el segmento superior del lóbulo inferior derecho y en el segmento lingular inferior, acompañados de pequeños nódulos centrolobulillares mal definidos, algunas con morfología en "árbol en brote". Corazón de tamaño aumentado, con crecimiento de cavidades izquierdas. Grandes vasos mediastínicos, permeables, de trayecto y calibre normales. Tronco de la arteria pulmonar de 27 mm de diámetro. Calcificaciones en vasos coronarios y en la aorta. Pequeñas adenopatías paracardíacas derechas. Imágenes sugerentes de varices en la región periesofágica distal. Cuerpo vertebral de T4 con una lesión lítica componente de partes blandas, así como otra pequeñas imágenes líticas de distribución difusa. Vía venosa yugular derecha con extremo distal en vena cava superior.

Impresión diagnóstica:
Imágenes de relleno alveolar bilaterales y nódulos centrolobulillares, sugerentes de compromiso inflamatorio-infeccioso. Nódulos pulmonares derechos de naturaleza indeterminada. Lesiones óseas vertebrales líticas múltiples concordante con diagnóstico de referencia. Ateromatosis aorto-coronaria.